Informe de TC de tórax

Antecedentes:
Cáncer de próstata, seguimiento. Se compara con tomografía de marzo de 2018.

Descripción de hallazgos:
Vía aérea principal permeable, con engrosamiento parietal difuso y algunas secreciones en el lumen de la tráquea y bronquio fuente derecho. Pequeño foco de relleno alveolar en la língula, de menor tamaño que en examen previo. Micronódulos centrolobulillares, algunos con distribución en "árbol en brote" en el lóbulo inferior derecho y, en menor medida, en el segmento lateral del lóbulo medio y lóbulo superior derecho, de menor cuantía que en estudio previo. Nódulos pulmonares sólidos bilaterales de distribución aleatoria, algunos de mayor tamaño que en examen previo, a modo de ejemplo, un nódulo del segmento anterior del lóbulo superior derecho que mide 12 mm previamente medía 10 mm (imagen 136) y otro nódulo peribroncovascular del segmento basal posterior del lóbulo inferior izquierdo que mide 13 mm medía 11 mm (imagen 243). Moderado enfisema pulmonar paraseptal y centrolobulillar. No se observa derrame pleural. Grandes vasos mediastínicos permeables y de calibre conservado. Placas de ateroma parcialmente calcificadas parietales aórticas. Corazón de tamaño normal, no se observa derrame pericárdico. Leve dilatación de arterias bronquiales desde la aorta descendente, de 3 mm. Linfonodos paratraqueal inferior derecho, subaórtico e hiliares bilaterales aumen nódulos pulmonares bilaterales sugerentes de implantes secundarios, de leve mayor tamaño. Pequeño foco de relleno alveolar la língula y signos de bronquiolitis tados de tamaño hasta 13 mm, sin cambios significativos. Nódulo esclerótico de 5 mm en el cuerpo vertebral L1, inespecífica, presente en estudio previo. Secuelas de fracturas costales derechas.

Impresión diagnóstica:
Pequeño foco de relleno alveolar en la língula, de menor tamaño. Signos de bronquiolitis infecciosa del pulmón derecho. Nódulos pulmonares bilaterales sugerentes de implantes secundarios, algunos de mayor tamaño. Adenopatías mediastínicas e hiliares bilaterales. Enfisema pulmonar moderado. Ateromatosis aórtica. Leve dilatación de arterias bronquiales.